TC de tórax
Hallazgos: Árbol traqueo-bronquial principal permeable. No se observa focos de condensación. Nódulo sólido de 5 mm en el segmento basal anterior del lóbulo inferior derecho (imagen 150). Nódulo sólido de 3 mm en el segmento basal lateral del lóbulo inferior izquierdo (imagen 172). Nódulo en vidrio esmerilado de 5 mm del lóbulo superior izquierdo (imagen 77). Banda atelectásica en el lóbulo superior izquierdo. No se observa derrame pleural. Corazón tamaño normal. Pericardio sin alteraciones Grandes vasos mediastínicos de trayecto y calibre conservados. Conglomerado adenopático hiliar derecho, adenopatía hiliar izquierda de 8 mm y subcarinal de 12 mm. Adenopatías axilares bilaterales la mayor de ellas a izquierda de 16 mm. Esqueleto torácico sin lesiones destructivas.
Impresión: Nódulos pulmonares de naturaleza indeterminada. Adenopatías hiliares bilaterales, subcarinal y axilares bilaterales.